Informe de TC de tórax

Descripción de hallazgos:
Árbol tráqueo-bronquial principal permeable. Grandes vasos mediastínicos de trayecto y calibre normal. Condensaciones en segmentos posteriores de ambos lóbulos inferiores. Engrosamiento del intersticio peribroncovascular, con algunos focos de vidrio esmerilado asociado a nódulos centrolobulillares con configuración en árbol en brote en lóbulo medio derecho y língula. Escaso derrame pleural. No se observa linfonodos mediastínicos aumentados de tamaño. Corazón de tamaño normal.

Impresión diagnóstica:
Los hallazgos descritos son sugerentes de un proceso inflamatorio-infeccioso.Signos de edema intersticial, podría corresponder a distress.